Tomografía computada de tórax

Hallazgos:
Examen técnicamente adecuado, con buena opacificación de la arteria pulmonar y sus ramas. No se observan defectos de llene en el árbol arterial pulmonar compatibles con trombos. Tronco de la arteria pulmonar de 27 mm de diámetro. Cámaras cardiacas de tamaño conservado, con relación VD/VI < 1. Grandes vasos mediastínicos sin alteraciones. Moderada cantidad de ateromatosis aortica. No se observan linfonodos mediastínicos aumentados de tamaño. Derrame pleural bilateral, sin loculaciones, moderado a derecha y leve a izquierda, atelectasia pasiva del lóbulo inferior derecho y subsegmentarias a izquierda. Pericardio sin alteraciones. Árbol traqueo-bronquial principal permeable. Ha aparecido, foco de condensación en el lóbulo superior derecho. Esqueleto torácico sin lesiones traumáticas ni infiltrativas evidentes.

Impresión diagnóstica:
Examen sin evidencias de tromboembolismo pulmonar. Foco de condensación del LSD, de etiologia infecciosa probablemente. Derrame pleural bilateral, moderado a derecha y leve a izquierda, con atelectasia pasiva del LID. Ateromatosis aortica.